Hallazgos:
Árbol tráqueo-bronquial principal permeable. Grandes vasos mediastínicos de trayecto y calibre normal. Nodulo de 3 mm en el segmento basal medial del lobulo inferior derecho. No se observa derrame pleural. No se observa linfonodos mediastínicos aumentados de tamaño. Corazón de tamaño normal.

Impresión diagnóstica:
Pequeño nodulo pulmonar de naturaleza indeterminada en el segmento mencionado.